Descripción de hallazgos:
El derrame pleural y escaso neumotórax derecho persisten sin variaciones significativas. El tubo de drenaje superior solo se insinúa en el tórax y el orificio de drenaje se encuentra fuera de la cavidad torácica. El tubo de drenaje inferior se encuentra bien situado en la cavidad pleural hacia la región posterior. En el parénquima han disminuido áreas de relleno alveolar en el pulmonar derecho especialmente en el lóbulo superior y lóbulo medio, persistiendo condensación en el lóbulo inferior adyacente a la lesión pulmonar operada. En el hemitórax izquierdo ya no se observa derrame pleural y en el parénquima ha disminuido la densidad de las condensaciones visualizadas de distribución preferentemente peribronquial y ha regresado gran parte de la condensación del lóbulo inferior izquierdo. Grandes vasos de configuración y calibre conservado. Adenopatías paratraqueales en la cadena mamaria derecha sin variaciones. Vía venosa con extremo insinuado en aurícula. Leve enfisema subcutáneo derecho.

Impresión diagnóstica:
Signos de hidroneumotórax derecho sin variaciones significativas. Disminución del compromiso pulmonar bilateral visualizado en estudio previo. Tubo de drenaje pleural superior insinuado sobre la cavidad torácica. Adenopatías mediastínicas más probablemente reactivas.